INFORME DE TC DE TÓRAX
DESCRIPCIÓN DE HALLAZGOS: No se observa neumotórax. Derrame pleural laminar a izquierda. Bandas atelectásicas subsegmentarias en los lóbulos inferiores. Pequeño foco de condensación en el segmento lingular inferior. El árbol traqueo bronquial principal se observa permeable. Escasas placas calcificadas en las paredes aórticas. No se observa colecciones periaórticas. Cámaras cardíacas de tamaño normal. No se observa derrame pericárdico. Fractura en el arco anterior de la cuarta y quinta costilla derecha. Fractura en el arco anterior de la cuarta a octava costilla izquierda. Dos nódulos periféricos de 5 mm de diámetro en el segmento basal lateral del lóbulo inferior izquierdo. Dos nódulos en el segmento lateral del lóbulo medio, de 5 y 4 mm de diámetro. Dos nódulos en el segmento medial del lóbulo medio de 3,5 y 6 mm.
IMPRESIÓN: Fracturas costales bilaterales. Foco de condensación lingular inferior. Pequeños nódulos pulmonares de naturaleza indeterminada en los segmentos mencionados.